Hallazgos:
Árbol traqueo-bronquial principal permeable. Pulmones adecuadamente insuflados, sin imágenes de condensación. Pequeño nódulo calcificado en el segmento lingular de 3 mm. Finas bandas atelectásicas basales bilaterales. No se observa derrame pleural ni neumotórax. Grandes vasos mediastínicos de calibre normal, sin alteraciones. No se observan linfonodos mediastínicos mayores de 10 mm. Corazón de tamaño normal, sin signos de derrame pericárdico. Fractura no desplazada del arco costal anterior de la tercera costilla derecha Incidentealmente se observa aumento del tamaño de la glándula tiroides.

Impresión:
Fractura costal derecha no desplazada. Pequeño nódulo calcificado izquierdo de aspecto benigno.